Informe de TC de tórax
Hallazgos: Tráquea y bronquios de calibre normal, permeables. Bandas atelectásicas subsegmentaria lingular y en ambos lóbulos inferiores. No hay evidencias de compromiso de áreas de vidrio esmerilado pulmonar bilateral. Persisten áreas de tenue retículo fino periférico bibasal. Leve enfisema y discretos tapones mucosos bronquiolares sin cambios. No se han agregado lesiones nodulares pulmonares ni áreas de condensación. Pequeños granulomas calcificados pulmonar bilateral, sin cambios. No se ha agregado derrame pleural. Corazón tamaño normal. Calcificaciones coronarias. Arteria pulmonar de calibre normal. Aorta de calibre y trayecto normales. Ateromatosis compleja con placas mixtas en aorta descendente, sin cambios. Tronco vasculares supraaórticos sin variación. No se han agregado adenopatías en mediastino. Glándula tiroides sin variación. No han agregado lesiones óseas destructivas. Leve hiperplasia glándula mamaria bilateral.
Impresión: Control Ca de páncreas. Examen sin evidencias de diseminación al tórax. Resolución del compromiso inflamatorio pulmonar respecto del estudio previo. Resto sin cambios.